Hallazgos:
Arbol traqueobronquial principal permeable. No se observa focos de condensación. Nódulo de 9 mm de diámetro en el segmento medial del lóbulo medio. Finas bandas atelectásicas en los lóbulos inferiores. No se observan linfonodos mediastínicos aumentados de tamaño. Algunas placas calcificadas en las paredes aórticas. Cámaras cardíacas de tamaño normal. Se observa una lesión expansiva en el arco posterior de la octava costilla izquierda con componente lítico y esclerótico.

Impresión diagnóstica:
Examen sin evidencias de infección pulmonar. Nódulo de naturaleza indeterminada en el lóbulo medio. Lesión costal posiblemente en relación a su enfermedad de base.